Hallazgos: Disminución de volumen de ambos lobulos inferiores, los que presentan bronquiectasias y focos de condensación en segmentos basales. Tambien se observa areas de mayor transparencia con pocos elementos vasculares, posiblemente secundario a bronquiolitis constrictiva asociada a las bronquiectasias. Adenopatías en el hilio derecho. Pequeño defecto de llene central en la arteria del lóbulo inferior izquierdo a nivel de la bifurcación para los segmentos basales. El tronco de la arteria pulmonar se observa de calibre normal. Cámara cardiaca de tamaño normal. Relación VD y VI menor a 1. Atertomatosis calcica aortica. Arteria subclavia derecha aberrante. Discreta dilatación de arterias bronquiales.
Impresión: Imágen compatible con trombo en ramas segmentarias basales del lóbulo inferior izquierdo. Bronquiectasias y focos de condensación en ambos lobulos inferiores